TC de tórax

Descripción de hallazgos:
Examen técnicamente adecuado, con buena opacificación de la arteria pulmonar y sus ramas. No se observan defectos de llene en el árbol arterial pulmonar compatibles con trombos. El tronco de la arteria pulmonar mide 26 mm de diámetro. Cámaras cardiacas de tamaño conservado, con relación VD/VI menor a uno. Aorta de calibre normal. No se observa linfonodos mediastínicos aumentados de tamaño. Árbol traqueo-bronquial principal permeable. No se observan condensaciones. Nódulo subpleural de 4 mm en el segmento basal lateral del lóbulo inferior izquierdo. Superficies pleurales y pericardio sin alteraciones. Esqueleto torácico sin lesiones óseas destructivas.

Impresión:
Examen sin evidencias de tromboembolismo pulmonar.